HALLAZGOS: Examen con buena opacificación de la arteria pulmonar y sus ramas.No se observan defectos de llene en el árbol arterial pulmonar compatibles con trombos. Tronco de la arteria pulmonar de 24 mm de diámetro. Cámaras cardiacas de tamaño conservado, con relación VD/VI < 1. Grandes vasos mediastínicos de trayecto y calibre normales. No se observan adenopatías mediastínicas. No se identifica derrame pleural ni neumotórax. Pie D central permeable. Pulmones poco insuflados. No se identifican focos de condensación ni nódulos sospechosos. Algunas atelectasias subsegmentarias bibasales, posiblemente por hipoinsuflación y decúbito. Esqueleto torácico sin lesiones óseas de aspecto agresivo.
IMPRESIÓN: Examen sin evidencias de tromboembolismo pulmonar.